Informe de TC de tórax

Hallazgos:
Examen técnicamente adecuado, con buena opacificación de la arteria pulmonar y sus ramas. No se observan defectos de llene en el árbol arterial pulmonar compatibles con trombos. Tronco de la arteria pulmonar de 22 mm de diámetro. Cámaras cardiacas con relación VD/VI < 1. Cardiomegalia a expensas de las cámaras izquierdas. Grandes vasos mediastínicos sin alteraciones. Placas de ateroma calcificadas en aorta y coronarias. Linfonodo epicárdico derecho de hasta 7 mm. No se observan otros linfonodos mediastínicos aumentados de tamaño. Várices periesofágicas y periaórticas. Leve derrame pleural derecho. Pleura izquierda y pericardio sin alteraciones. Árbol traqueo-bronquial principal permeable. Pulmones adecuadamente insuflados, sin imágenes focos de condensación ni nódulos mayores a 4 mm. Atelectasia parcial del LID secundaria al derrame. Algunos quistes en el pulmón izquierdo de aspecto enfisematoso. Esqueleto torácico sin lesiones traumáticas ni infiltrativas evidentes. Adenopatías cervicales inferiores de hasta 13 mm. Signos de daño hepático crónico. Esplenomegalia. Ascitis. Derivación portosistémica.

Impresión diagnóstica:
Examen sin evidencias de tromboembolismo pulmonar. Leve derrame pleural derecho con atelectasia pasiva en el LID. Cardiomegalia. Ateromatosis aortocoronaria. Adenopatías cervicales inferiores. Signos de daño hepático crónico con ascitis, esplenomegalia y circulación colateral.